Antecedentes clínicos: Control. Cáncer. Colorrectal 2014. Tabaquismo suspendido. Nódulos pulmonares. Se compara con tomografía de mayo de 2019.
Descripción de hallazgos: Cambios postquirúrgicos metastasectomía de los nódulos pulmonares de mayor tamaño, persistiendo escasos nódulos, todos menores de 3 mm y estables de tamaño respecto a estudio previo (a modo ejemplo en segmentos apicales derecho e izquierdo imágenes 41 y 50 respectivamente). No han aparecido nuevos nódulos pulmonares. Persiste el discreto engrosamiento de las paredes bronquiales, leve enfisema paraseptal y trazas de centroacinar. No se observa derrame pleural. Bandas parenquimatosas bilaterales asociadas a las suturas pulmonares. Aorta torácica y arteria pulmonar de calibre conservado. Placas ateromatosas cálcicas aórticas y coronarias. Corazón de tamaño normal. Pericardio fino, sin derrame. Linfonodos hiliares y mediastínicos de tamaño normal. Estructura ósea sin lesiones infiltrativas evidentes. Disminución de altura cuerpo vertebral de L1. Secuelas de fracturas de arcos costales posterolaterales izquierdos sexto, séptimo y octavo, que no estaban presentes en estudio previo. El octavo arco costal izquierdo, con signos de mal consolidación.
Impresión diagnóstica: Cambios postquirúrgicos post metastasectomía. Persisten escasos pequeños nódulos (menores de 3 mm), estables. Secuelas de fracturas de arcos costales izquierdos. Resto del estudio sin cambios.